Informe de TC de tórax
Hallazgos: Árbol traqueobronquial principal permeable. Foco de condensación de morfología redondeada en el segmento superior del lóbulo inferior izquierdo, con ocupación del lumen bronquial por contenido denso para el mismo segmento. Opacidad en vidrio esmerilado parcheado bilateral, leve engrosamiento septal y algunas opacidades nodulares periféricas, estas últimas algo más abundantes en las regiones posteriores de ambos lóbulos superiores. Atelectasias subsegmentarias bibasales. Nódulo paracisural y de morfología poligonal de 7 mm en el lóbulo medio, con el aspecto de un linfonodo intrapulmonar. No se identifica derrame pleural ni pericárdico. Grandes vasos mediastínicos de trayecto y calibre conservados. Corazón de tamaño normal. No se observan linfonodos mediastínicos mayores de 10 mm. Adenopatía hiliar derecha de 12 mm y algunas axilares de morfología redondeada, a derecha de hasta 10 mm. Esqueleto torácico sin lesiones traumáticas ni destructivas evidentes. Catéter yugular derecho con extremo distal en vena cava superior.
Impresión diagnóstica: Foco de condensación en el lóbulo inferior izquierdo con oclusión de un bronquio segmentario . Se sugiere controlar la evolución. Opacidades en vidrio esmerilado y algunas nodulares, de posible origen inflamatorio - Infeccioso. Adenopatías hiliar derecha y axilares.